Descripción de hallazgos: Se obtiene adecuado contraste de la arteria pulmonar y sus ramas. Tronco de la arteria pulmonar de calibre normal (23 mm). No se observan defectos de llenado intraluminal en la arteria pulmonar y sus ramas. Cámaras cardiacas de tamaño normal. Relación VD/VI menor a 1. Árbol tráqueo-bronquial principal permeable. Grandes vasos mediastínicos de trayecto y calibre normal. El nódulo periférico de 5 mm en el segmento superior no ha variado de tamaño. Imágenes de enfisema centrolobulillar en lóbulos superiores. No se observa derrame pleural. No se observa linfonodos mediastínicos aumentados de tamaño. Corazón de tamaño normal.
Impresión diagnóstica: Enfisema centrolobulillar. Nódulo pulmonar de naturaleza indeterminada , estable en tamaño.